TC de tórax
Hallazgos: Árbol traqueobronquial principal permeable. No se observan focos de condensación ni nódulos sospechosos. Superficies pleurales y pericardio sin alteraciones. No se observa derrame pleural. Corazón de tamaño normal. Grandes vasos mediastínicos de trayecto y calibre habitual. No se observan linfonodos mediastínicos aumentados de tamaño. Estructura ósea visibles sin lesiones de aspecto agresivo.
Impresión diagnóstica: Examen sin hallazgos de significado patológico.